Antecedentes clínicos de osteosarcoma de fémur metastásico. Metastasectomías pulmonares. Se dispone de tomografía computada del 10 de enero de 2018 para comparar. Hallazgos. Incremento de tamaño del nódulo parcialmente calcificado en el lóbulo inferior izquierdo de 8 mm (imagen 158) en la actualidad siendo previamente 3 mm. Nódulo sólido de 24 mm no calcificado en el segmento basal lateral del lóbulo inferior izquierdo (imagen 182) previamente medía 7 mm. Ha aparecido un nódulo de 7 mm en el segmento superior del lóbulo inferior derecho (imagen 107) y otro nódulo parcialmente calcificado de 15 mm peribroncovascular en el segmento apical del lóbulo superior derecho (imagen 89). Restantes nódulos pulmonares estables. Cambios postquirúrgicos pulmonares bilaterales, sin variación. No se han agregado focos condensantes. Tráquea y bronquios de calibre normal. No se visualiza derrame pleural. Corazón de tamaño normal, desplazado hacia anterior. Grandes vasos mediastínicos permeables y de calibre conservado. Dilatación de arterias bronquiales e intercostales hasta 3 mm. Gran hernia diafragmática, similar a estudios previos. Adenopatía parcialmente calcificada subaórtica de 16 mm, no presente en examen previo. Catéter de quimioterapia con extremo distal en vena cava superior. No se han agregado lesiones óseas. Secuela de fractura costal derecha.

Impresión:
Progresión de enfermedad metastásica torácica, con aparición de algunos nódulos pulmonares y de una adenopatía mediastínica y aumento de tamaño de varios otros nódulos bilaterales. Resto del examen sin variación significativa.